INFORME DE TC DE TÓRAX

HALLAZGOS:
Se mantiene obliterado el bronquio del segmento anterior del LSD, resto del árbol traqueo-bronquial principal permeable. Ha aumentado de tamaño la masa del LSD, actualmente mide 58 x 87 mm en el plano axial, contacta la vena cava superior, con un fino plano de clivaje adiposo que la separan. Han aparecido múltiples nódulos y masas en todos los lóbulos pulmonares, algunos de ellos cavitados, los de mayor tamaño se encuentran en los lóbulos inferiores, donde confluyen obliterando algunos bronquios subsegmentarios basales posterior y lateral del LID, provocando atelectasia distal. Los nódulos descritos se encuentran rodeados de vidrio esmerilado. También hay algunas densidades centrolobulillares en vidrio esmerilado en el lóbulo inferior izquierdo. No se observa neumotórax ni derrame pleural. Corazón de tamaño normal. No se observa derrame pericárdico. Grandes vasos mediastínicos de calibre normal. El tronco de la arteria pulmonar mide 29 mm. Ateromatosis calcificada del arco aórtico, vasos supraaórticos y aorta descendente. Han aumentado de tamaño los linfonodos paratraqueales superiores e inferiores derechos, que alcanzan los 10 mm en su eje corto, han aparecido otros subcarinales, hiliares derechos, subaórticas y retrocrurales, algunos con pequeñas calcificaciones. Linfonodos cervicales izquierdos de hasta 13 mm Nódulos de Schmörl multisegmentarios. No se observa lesiones óseas de aspecto agresivo. Foco esclerótico en el arco costal anterior quinto izquierdo. Pequeña hernia hiatal por deslizamiento. Esteatosis hepática. Sobredistensión vesicular. Adenopatías retroperitoneales.

IMPRESIÓN:
Masa del LSD de mayor tamaño que en estudio previo. Aparición de múltiples nódulos y masas pulmonares bilaterales, con las características descritas. El vidrio esmerilado circundante y las densidades centrolobulillares del lóbulo inferior izquierdo, dado el antecedente clínico, pueden corresponder a focos de hemorragia alveolar o ser de origen inflamatorio. Adenopatías cervicales izquierdas, mediastínicas y retroperitoneales. Ateromatosis aórtica y de vasos supraaórticos.